Descripción de hallazgos: Aorta torácica de calibre y trayecto conservados en todos sus segmentos, con extensa ateromatosis parcialmente calcificada marginal, con algunos áreas de superficie irregular, sin evidencias de ulceras penetrantes, signos de disección ni aneurismas. Medidas de la aorta Segmento: Anillo valvular aórtico 25 Porción sinusal 33 Unión sino-tubular 27 Aorta ascendente proximal 32 Aorta ascendente distal 31 Arco aórtico transverso 29 Arco aórtico distal 30 Istmo 30 Aorta descendente 27 Aorta infradiafragmática 25 Ateromatosis cálcica de arterias coronarias. Tronco de la arteria pulmonar de 24 mm de diámetro. Corazón de tamaño normal. Linfonodos mediastínicos menores de 10 mm. Superficies pleurales y pericardio sin alteraciones. Árbol traqueo-bronquial principal permeable. Se observan bronquiectasias cilindricas y varicosas en el lóbulo superior derecho, asociada a algunos signos de bronquiolitis constrictiva. No se observan imágenes de condensación. No se identifican nódulos pulmonares mayores de 4 mm. Escaso enfisema centrolobulillar y algunos quistes pulmonares de hasta 25 mm en LM.
Impresión: Ateromatosis aorto-coronaria. Bronquiectasias y signos de enfermedad de la vía aérea en ubicaciones descritas.